TOMOGRAFÍA COMPUTADA DE TÓRAX

DESCRIPCIÓN DE HALLAZGOS:
Tráquea y bronquios principales permeables. En el segmento medial se observa ocupación del bronquio segmentario, sin evidente imagen nodular endobronquial. Foco de condensación rodeado de un halo de vidrio esmerilado, que se extiende al segmento posterior e impresiona corresponder a un foco de sangramiento pulmonar. No se observa una masa definida ni nódulos sospechosos. No hay imágenes sugerentes de un secuestro pulmonar. Nódulo de 12 mm en el plano de la cisura menor. Enfisema pulmonar de predominio centrolobulillar mayor en las regiones medias y superiores. Patrón lineal irregular de predominio periférico asociado a tenue aumento de atenuación en vidrio esmerilado. No se observa derrame pleural. Grandes vasos del mediastino de trayecto y calibre conservado. Ateroesclerosis aórtica. Las arterias bronquiales se observan levemente dilatadas y se visualizan hasta las regiones hiliares. No hay evidencias de defectos de llene en el territorio vascular pulmonar. Corazón de tamaño normal. Pericardio sin alteraciones. Linfonodos hiliares y mediastinos de tamaño normal. No se observan adenopatías supraclaviculares o axilares. Nódulo tiroideo derecho de 3 cm de diámetro. Disminución de altura de la plataforma superior del cuerpo vertebral de T12.

IMPRESIÓN DIAGNÓSTICA:
Foco de condensación en el segmento medial del lóbulo inferior derecho, con vidrio esmerilado adyacente que impresiona corresponder a sangramiento pulmonar. Ocupación del bronquio para el segmento medial del LID. Leve dilatación de arterias bronquiales. Nódulo pulmonar derecho, posiblemente un linfonodo intrapulmonar. Enfisema pulmonar. Signo de enfermedad intersticial asociada al tabaco. Ateroesclerosis aórtica. Nódulo tiroideo derecho.